Informe de TC de tórax

Descripción de hallazgos:
Tráquea y bronquios fuentes permeables. Grandes vasos mediastínicos de calibre y trayecto conservado. Pulmones bien insuflados. No se observan condensaciones ni nódulos. Corazón de tamaño conservado. No se observa linfonodos mediastínicos aumentados de tamaño.

Impresión:
Sin hallazgos patológicos significativos.